TC de tórax
Hallazgos: Árbol tráqueo-bronquial principal permeable. No se observan imágenes de condensación ni nódulos de aspecto sospechoso. Se han resuelto completamente las opacidades en vidrio esmerilado lingulares y del lóbulo superior derecho, visibles en estudio previo. Superficies pleurales y pericardio sin alteraciones. No se observa derrame pleural. Grandes vasos mediastínicos de trayecto y calibre normal. Corazón de tamaño normal. No se observan linfonodos mediastínicos ni hiliares aumentados de tamaño. No se identifican lesiones traumáticas ni destructivas en el esqueleto torácico.
Impresión diagnóstica: Examen sin evidencia de diseminación de primario conocido. Resolución las opacidades en vidrio esmerilado de aspecto infeccioso-inflamatorio.